Informe de TC de tórax

Hallazgos:
Árbol traqueo-bronquial principal permeable. Nódulo en segmento apical del lóbulo superior derecho (imagen 108) mide 9 mm (previamente 7 mm) Nódulo en segmento lingular superior (imagen 187) mide 9 mm (previamente 6 mm). Resto de nódulos sin variaciones significativas. No han aparecido nuevos nódulos pulmonares mayores a 4 mm No se observan imágenes de condensación. Cambios cicatriciales en la base del hemitórax izquierdo, sin cambios. Supeficies pleurales y pericardio sin alteraciones. No se observa derrame pleural. Grandes vasos mediastinicos de trayecto y calibre normales. Placas de ateroma calcificadas en aorta, vasos supraaorticos y arterias coronarias. Corazón de tamaño normal. No se observan linfonodos mediastínicos, supraclaviculares ni axilares aumentados de tamaño. Linfonodo hiliar derecho de 7 mm. Sin cambios. Esqueleto torácico sin lesiones traumaticas ni infiltrativas.

Impresión:
Aumento de tamaño de dos nódulos pulmonares, según lo descrito. Resto sin cambios significativos.